Informe de TC de tórax
Hallazgos: Nódulos pulmonares derechos de aspecto inespecífico, sin cambios de tamaño significativo con respecto a examen previo. Ateromatosis cálcica de la aorta torácica Los hallazgos descritos en relación a la vesícula biliar, son inespecíficos, podrían corresponder a un proceso neoplásico, se sugiere evaluar dirigidamente con RM con uso de contraste ev.